INFORME DE TC DE TÓRAX
DESCRIPCIÓN DE HALLAZGOS: Artefacto de movimiento respiratorio, en este contexto no identifico defectos de llene en el tronco de la arteria pulmonar y sus ramas principales sugerentes de trombos. Corazón de tamaño aumentado, conservando adecuada relación del VD/ VI. Calcificaciones coronarias. Tronco de la arteria pulmonar de calibre normal, mide 29 mm. Moderado derrame pericárdico, con espesor de 21 mm. Moderado derrame pleural derecho, de densidad líquida y sin signos de loculación. Algunas adenopatías paratraqueales derechas, prevasculares y paraaórticas de hasta 11 mm. Vía aérea central permeable. Extensos focos de condensación bilaterales y de distribución más bien asimétrica de predominio derecho, comprometiendo el lóbulo medio e inferior. También se aprecia otro extenso foco de condensación de menor densidad en la língula. y múltiples focos de condensación nodulares que predominan en el lóbulo superior izquierdo. Opacidades en vidrio esmerilado se observan prácticamente en todos en los restantes lóbulos pulmonares. Esqueleto torácico con alteración difusa de su densidad, posiblemente en contexto de nefropatía crónica, sin identificar lesiones agresivas evidentes.
IMPRESIÓN: Estudio negativo para tromboembolismo pulmonar. Extensos focos de condensación bilaterales de distribución asimétrica, con compromiso predominante del campo pulmonar derecho. Pudieran tener un origen inflamatorio infeccioso, considerar germen atípico. Otras etiologías no son descartables. Moderado derrame pleural derecho. Moderado derrame pericárdico. Cardiomegalia. Ateromatosis de vasos coronarios.